Descripción de hallazgos:
Árbol tráqueo-bronquial principal permeable. Derrame pleural masivo derecho, asociado a atelectasia pasiva del parénquima pulmonar ipsilateral, que respeta solo parcialmente el segmento apical del LSD. En el lóbulo medio se observa imagen hipodensa, de contorno irregular, de 54 x 40 mm. Engrosamiento pleural derecho irregular y nodular difuso. Nódulo sólido, mal definido de 11mm, con broncograma aéreo, en el segmento anterior del LSI. Nódulo sólido, definido, de 6 mm, en el segmento apicoposterior del LSI. Grandes vasos mediastínicos de calibre normal, con desplazamiento del mediastino a izquierda. Tronco de arteria pulmonar de calibre normal, mide 20 mm. No se observa linfonodos mediastínicos aumentados de tamaño. Corazón de tamaño normal. Discreto derrame pericárdico.

Impresión:
Derrame pleural derecho masivo, asociado a engrosamiento pleural difuso de aspecto neoplasico. Masa del lobulo medio. Nodulo de aspecto neoplasico del lobulo superior izquierdo. Nodulo de naturaleza indeterminada en el segmento apicoposterior del LSI.